Antecedentes: Hepatitis C.
Descripción de hallazgos: Tráquea y bronquios permeables. Quiste enfisematoso aislado en el lóbulo superior derecho. Atelectasias posteriores bilaterales y derrame pleural marginal. Aorta torácica y tronco de la arteria pulmonar de calibre conservado. Corazón de tamaño normal. No se observan adenopatías mediastínicas o hiliares. Sonda enteral avanzada abdomen. Vía venosa con extremo en vena cava superior. Estructura ósea sin lesiones.
Impresión diagnóstica: Atelectasias posteriores bilaterales. Derrame pleural marginal bilateral.